TC DE TÓRAX
HALLAZGOS: Vía aérea central permeable. Parénquima pulmonar poco insuflado, cicatrices lineales en segmento anteromedial del lóbulo inferior izquierdo y la língula. No hay masas o nódulos pulmonares sospechosos. No hay derrame pleural ni pericárdico. Sutura con alambres de esternotomía. Corazón aumentado de tamaño, dilatación de cavidades derechas. Corazón aumentado de tamaño, imagen hipodensa en tercio medio del septo interventricular compatible con cierre de comunicación interventricular. No observo adenopatías hiliares ni mediastínicas. Calcificación severa de la curvatura menor del arco. No hay lesión ósea destructiva.
IMPRESIÓN DIAGNÓSTICA: Sin evidencia de diseminación torácica. Cardiomegalia, signos de hipertensión pulmonar. Ateromatosis aórtica.